TC de tórax
Hallazgos: Árbol tráqueo bronquial principal permeable. No se observa focos de condensación. Se han resuelto las opacidades nodulares centrolobulillares visibles en estudio previo. También se han resuelto las adenopatías hiliares. Nódulo de 2 mm en el lóbulo superior derecho (Imagen 47), sin cambios. Superficies pleurales y pericardio sin alteraciones. Corazón de tamaño normal. Grandes vasos mediastínicos de calibre y trayecto habituales. El linfonodo mediastínico paratraqueal inferior izquierdo, actualmente mide 6 mm (previamente 8 mm). Esqueleto torácico sin lesiones infiltrativas. Reservorio de quimioterapia pectoral derecho, con catéter con extremo distal en aurícula derecha.
Impresión: Resolución de los nódulos centrolobulillares derechos y adenopatías hiliares. Pequeño nódulo pulmonar sin cambios respecto a estudio previo.